HALLAZGOS:
Árbol traqueo-bronquial principal permeable. Parénquima pulmonar sin imágenes de condensación. Nódulos pulmonares sólidos bilaterales, de hasta 7 mm, sin cambios de tamaño ni composición respecto a estudio previo (actualmente imágenes 49, 52, 70, 100, 103, 137, 145 y 149, 167). No se han agregado nuevos nódulos pulmonares. Superficies pleurales y pericardio sin alteraciones. Corazón de tamaño normal. Grandes vasos mediastínicos de calibre normales. Arteria subclavia derecha aberrante, como variante anatómica. No se observa linfonodos mediastínicos aumentados de tamaño. Múltiples imágenes óseas líticas, de predominio axial, sin cambios significativos respecto estudio previo. Entesofito de T5. Pequeñas imágenes óseas líticas de contornos bien delimitados, principalmente en el esqueleto axial, sin cambios. La lesión hepática del segmento V, no presenta cambios significativos de tamaño, mide 21 mm en su eje mayor.

IMPRESIÓN:
Nódulos pulmonares subsólidos bilaterales, estables en tamaño y número.